TOMOGRAFÍA COMPUTADA DE TÓRAX

HALLAZGOS:
Se logra adecuado contraste a nivel de arteria pulmonar y ramas segmentarias. No se observan defectos de llene sugerentes de trombos. Arteria pulmonar a nivel de la bifurcación de calibre normal. Relación VD/VI menor a 1. Corazón aumentado de tamaño a expensas de ambas auriculas. Árbol tráqueo-bronquial principal permeable. Grandes vasos mediastínicos de trayecto y calibre normal. Edema del intersticio axial y periferico. Moderado derrame pleural bilateral. Focos de relleno alveolar en ambos lóbulos inferiores, perifericos, posiblemente por atelectasia pasiva. No se observa linfonodos mediastínicos aumentados de tamaño. Tiroideas aumentado de tamaño

IMPRESIÓN DIAGNÓSTICA:
Examen negativo para tromboembolismo pulmonar. Signos sugerentes de edema pulmonar. Focos de condensación en ambos lóbulos inferiores. Moderado derrame pleural bilateral. Crecimiento biauricular. Bocio difuso.